TC de tórax

Hallazgos:
Examen técnicamente adecuado, con buena opacificación de la arteria pulmonar y sus ramas. No se observan defectos de llene en el árbol arterial pulmonar compatibles con trombos. Tronco de la arteria pulmonar de 26 mm de diámetro. Cámaras cardiacas de tamaño conservado, con relación VD/VI < 1. Nacimiento de la arteria carótida izquierda, del tronco braquiocefálico derecho. Extensas placas de ateroma parcialmente calcificadas, con extensión hacia los vasos supraáorticos. algunas de ellas se aprecian gruesas y de contornos irregulares a nivel del cayado y el aorta descendente proximal. No se observan linfonodos mediastínicos aumentados de tamaño. No se observa derrame pleural ni pericardico. Árbol traqueo-bronquial principal permeable. En ambos campos pulmonares se observan opacidades en vidrio esmerilado redondeadas, multifocales, bien definidas de distribución predominantemente periféricas, asociado a leve engrosamiento intersticial. Focos de condensación en los segmentos basales posteriores derechos y en menor medida a izquierda. Pequeña hernia hiatal. Esqueleto torácico sin lesiones.

Impresión:
Examen sin evidencias de tromboembolismo pulmonar Neumonia multifocal bilateral con patrón imagenológico típicamente reportado para COVID 19. Ateromatosis cálcica aortica, vasos supraaorticos, con placas complejas en el cayado.